Descripción de hallazgos: Persiste el engrosamiento de la pared traqueal y con disminución de calibre de la región subglótica, mayor que en estudios previos. Secreciones en la tráquea. Bronquios principales y segmentarios permeables, de calibre conservado. No se observa focos de condensación ni nódulos sospechosos. Atelectasias subsegmentarias bibasales y en lóbulo medio. No se observa engrosamiento ni derrame pleural. Corazón de tamaño normal. No se observa engrosamiento ni derrame pericárdico. Grandes vasos mediastínicos de trayecto y calibre conservados. No se observan adenopatías hiliares ni mediastínicas. Esqueleto torácico sin evidencia lesión ósea traumática ni destructiva.
Impresión: Engrosamiento de la pared traqueal y estenosis subglótica, mayor que en estudios previos No se observan otros hallazgos.